Antecedentes:
Lupus, sospecha de vasculitis.

Descripción de hallazgos:
Vía aérea principal permeable. No se observa condensaciones ni nódulos pulmonares de carácter sospechoso. Superficie pleural lisa, no se observa derrame. Pequeño nódulo tiroideo izquierdo. Grandes vasos mediastínicos permeables y de calibre normal. Corazón de tamaño normal. No se observa derrame pericárdico. Linfonodos mediastínicos prevasculares, subaórtico, paratraqueales superiores derechos y paraesofágicos aumentados de tamaño hasta 12 mm a nivel paratraqueal superior derecho. Nódulo sólido de 20 x 24 mm en el mediastino anterior, por delante de la aorta ascendente, contacta el pericardio, no presenta alteraciones del tejido adiposo circundante, áreas quísticas ni calcificaciones. No se observa lesiones óseas destructivas o traumáticas.

Impresión diagnóstica:
Pequeñas adenopatías mediastínicas. Nódulo mediastínico anterior derecho, inespecífico, puede corresponder a adenopatía. Nódulo tiroideo izquierdo.